TC de tórax
Descripción de hallazgos: Árbol traqueo-bronquial principal permeable. No se observa focos de condensación ni nódulos sospechosos. Moderado enfisema pulmonar de predominio centrolobulillar bilateral, más evidente en lóbulos superiores, donde forma algunas bulas de hasta 15 mm. Quiste pulmonar de pared fina, de 14 mm, en segmento basal lateral de LII. Corazón de tamaño normal. No se observa derrame pleural ni pericárdico. Grandes vasos mediastínicos permeables. No se observa linfonodos mediastínicos aumentados de tamaño. Esqueleto torácico sin evidencia de lesiones infiltrativas. Secuelas de fracturas costales bilaterales. Pequeño nódulo tiroideo a derecha de 5 mm hipodenso. Reservorio de quimioterapia en región pectoral izquierda, conectado a catéter subclavio ipsilateral, con extremo distal en vena cava inferior.
Impresión: Sin evidencias de diseminación de primario conocido en el tórax. Moderado enfisema pulmonar. Pequeño nódulo tiroideo derecho.